Tomografía computada de tórax
Hallazgos: Árbol tráqueo bronquial principal permeable. En el parénquima pulmonar persiste un pequeño nódulo de aspecto más bien lineal adyacente al arco aórtico en el segmento ápico-posterior del lóbulo superior izquierdo, de unos 3 mm de diámetro, sin cambios respecto a examen previo. No observo nuevos nódulos pulmonares. No observo adenopatías mediastínicas. Aorta y arteria pulmonar de calibre normal. No hay derrame pleural ni pericárdico. Corazón de tamaño normal.
Impresión: Pequeño nódulo pulmonar, estable, resto de la exploración sin hallazgos de significado patológico.